Hallazgos: Árbol traqueobronquial el principal permeable. Bronquiectasias cilíndricas y quísticas en la língula y, en menor medida, en el lóbulo superior derecho. Dilataciones bronquiolares focales aisladas en el lóbulo inferior derecho. Foco de condensación de distribución peribroncovascular que compromete el lóbulo superior derecho. Otros focos en vidrio esmerilado en el lóbulo superior izquierdo y en la periferia del segmento apical del lóbulo superior derecho. Leve enfisema paraseptal y centrolobulillar en lóbulos superiores. Superficies pleurales y pericardio sin alteraciones. Corazón de tamaño normal. Grandes vasos mediastínicos de trayecto y calibre normales. Ateromatosis cálcica aórtica y de arterias coronarias. Linfonodos mediastínicos de hasta 10 mm e hiliar derecho aumentados de tamaño, miden hasta 13 mm. Esqueleto torácico sin lesiones traumáticas ni destructivas.
Impresión: Neumonía bilateral. Pequeñas adenopatías mediastínicas e hiliar derecha. Leve enfisema pulmonar. Bronquiectasias bilaterales. Ateromatosis aortocoronaria.